HALLAZGOS: Examen técnicamente adecuado, con buena opacificación de la arteria pulmonar y sus ramas. Dilatación y defectos de llenado en ramas segmentarias basales posterior, anteromedial y lateral del lóbulo inferior izquierdo, compatibles con trombos, con extensión ramas subsegmentarias. Tronco de la arteria pulmonar normal, mide 28 mm de diámetro. Cámaras cardiacas de tamaño conservado, con relación VD/VI < 1. Prótesis de aorta ascendente. Extensas calcificaciones parietales aórticas, con aparente flap de disección de aorta descendente con calcificaciones en la superficie, de aspecto crónico. Masa adenopática cervical inferior derecha, la cual genera desplazamiento y compresión de las estructuras adyacentes, lo que determina dilatación y contenido hipodenso en el lumen de la vena yugular interna, compatible con trombo, con extensión a la vena braquiocefálica derecha. Otros conglomerados de adenopatías mediastínicas bilaterales en localización paratraqueal superior e inferior derecha, retrotraqueal y subcarinal de hasta 55 mm. Conglomerado de adenopatías hiliares derechas de hasta 32 mm, con disminución de calibre del bronquio fuente asociada. Superficies pleurales y pericardio sin alteraciones. Corazón de tamaño normal, no se observa derrame pericárdico. Calcificaciones coronarias. Árbol traqueo-bronquial principal permeable. Secreciones en bronquios fuentes. Parénquima pulmonar presenta enfisema moderado de predominio en lóbulos superiores. Masa de bordes mal definidos cavitada en el segmento superior del lóbulo inferior derecho, de aproximadamente 47 mm en su eje mayor axial, contacta la superficie pleural y amputa las estructuras vasculares adyacentes. Nódulo sólido de 14 mm en segmento posterior de lóbulo superior derecho (imagen 119) que contacta la cisura mayor y control nódulo paracisural en el segmento superior del lóbulo inferior derecho de 9 mm (imagen 147). Nódulo calcificado en el mismo segmento, benigno. Bronquiolectasias por tracción y algunas opacidades reticulares subpleurales en los lóbulos inferiores. Cambios degenerativos en columna dorsal. No se identifica lesiones óseas infiltrativas. En cortes abdominales destaca nódulos suprarrenales bilaterales pálidos, el mayor a derecha mide 34 mm. Nódulos hipodensos exofíticos renal bilateral de aspecto quístico.
IMPRESIÓN: Tromboembolismo pulmonar segmentario izquierdo, sin signos de sobrecarga ventricular derecha. Masa cavitada del lóbulo mayor derecho, de aspecto neoplásico, asociado a conglomerados adenopáticos hiliar, mediastínico y cervical inferior derechos. Trombosis de aspecto reciente de la vena yugular derecha. Moderado enfisema pulmonar y fibrosis pulmonar. Nódulos pulmonares derechos y masas suprarrenales bilaterales, con respecto a implantes secundarios. Ateromatosis aortocoronaria y signos de disección aórtica crónica descendente.